TC DE TÓRAX

HALLAZGOS:
Tráquea y grandes bronquios permeables, de calibre normal. Pulmones adecuadamente insuflados, finas opacidades centrolobulillares en la língula y pequeño foco mal delimitado periférico de vidrio esmerilado del lóbulo inferior izquierdo, de aspecto inflamatorio. No observo nódulos pulmonares sospechosos. Corazón y grandes vasos mediastínicos de calibre y trayecto normal. No observo adenopatías mediastínicas. No hay alteraciones de la pleura ni el pericardio. Adenopatía epicárdica anterior, de 10 mm (imagen 207) que en retrospectiva no presenta variaciones significativas al comparar con estudio previo. No observo lesiones óseas destructivas.

IMPRESIÓN:
Adenopatía epicárdica anterior, sin variaciones significativas.